TC de tórax

Hallazgos:
Árbol traqueo-bronquial principal permeable. Atelectasias subsegmentarias en ambos lóbulos inferiores. Superficies pleurales y pericardio sin alteraciones. Corazón de tamaño normal. Grandes vasos mediastínicos de trayecto y calibre normales. No se observan linfonodos mediastínicos aumentados de tamaño. Rasgos de fractura en la novena, décima y undécima costillas derechas, sin desplazamiento significativo de los segmentos óseos.

Impresión:
Rasgos de fractura en la novena, décima y undécima costillas derechas, sin desplazamiento significativo de los segmentos óseos. Atelectasias subsegmentarias en ambos lóbulos inferiores.